TC DE TÓRAX
HALLAZGOS: Examen técnicamente adecuado, con buena opacificación de la arteria pulmonar y sus ramas. No se observa defectos de llene en el árbol arterial pulmonar sugerentes de trombos. Tronco de la arteria pulmonar de 27 mm de diámetro. Cámaras cardiacas de tamaño conservado, con relación VD/VI < a 1. Leve a moderado derrame pericárdico, de menor cuantía. Catéter venoso central yugular y de inserción periférica derechos, ambos con extremo distal en vena cava superior. Sonda enteral con extremo distal en estómago. No se observa adenopatías mediastínicas. Derrame pleural moderado a derecha y laminar a izquierda, de mayor cuantía. Árbol traqueo-bronquial principal permeable. Tubo endotraqueal con extremo distal bajo, a 10 mm de la carina. Escasas secreciones traqueales. Atelectasia cicatricial parcial del lóbulo superior derecho. Leve menor extensión de las opacidades en vidrio esmerilado de similar distribución y persistencia de algunas bandas parenquimatosas subpleurales en las bases. No se observa lesiones óseas de aspecto agresivo.
IMPRESIÓN DIAGNÓSTICA: Sin evidencia de tromboembolismo pulmonar. Derrame pleural moderado a derecha y laminar a izquierda, de mayor cuantía. Leve a moderado derrame pericárdico, de menor cuantía. Leve regresión del componente en vidrio esmerilado respecto al estudio previo, con persistencia de bandas parenquimatosas residuales. Tubo traqueal con extremo distal en posición baja.